Tomografía computada de tórax
Descripción de hallazgos: Árbol tráqueo-bronquial principal permeable. Grandes vasos mediastínicos de trayecto y calibre normal. Atelectasia del LID y de segmentos basales de LII, asociados a condensaciones de los segmentos descritos. Moderado derrame pleural bilateral mayor a derecha. No se observa linfonodos mediastínicos aumentados de tamaño. Corazón de tamaño normal.
Impresión: Focos de condensación y atelectasias de ambos lobulos inferiores. Moderado derrame pleural bilateral, de predominio derecho.